Hallazgos: Árbol tráqueo bronquial principal permeable. Pulmones adecuadamente insuflados, con algunas opacidades pequeñas en vidrio esmerilado en el lóbulo superior izquierdo. No se observan nódulos pulmonares mayores a 2 mm. También se observan pequeñas imágenes quísticas bibasales inespecíficas. Pequeño derrame pleural posterior izquierdo, con algunos contornos convexos. Derrame pleural laminar derecho. Pericardio sin alteraciones. Corazón de tamaño normal. Leve engrosamiento pericárdico. Grandes vasos mediastínicos de trayecto y calibre normales. La arteria pulmonar principal mide 29 mm., la aorta ascendente 33 mm y la aorta descendente 24 mm. Se observan calcificaciones en el arco aórtico. No se observa linfonodos mediastínicos aumentados de tamaño. Secuelas de fracturas antiguas en la quinta y sexta costilla, el resto del esqueleto torácico sin alteraciones.
Impresión: Derrame pleural izquierdo leve y marginal derecho. Pequeñas opacidades en vidrio esmerilado izquierdas, de carácter inespecífico. Ateromatosis calcificada del arco aórtico.